TC de tórax
Hallazgos: Arbol traqueobronquial principal permeable. Atelectasia con disminución de volumen y derrame laminar asociado en el lóbulo inferior izquierdo. No observo focos de condensación ni masas pulmonares. En el mediastino se ven signos de una cirugía de revascularización miocárdica, con esternotomía consolidada. No observo adenopatías mediastínicas. Corazón moderadamente aumentado de tamaño. No hay derrame pericárdico. Las imágenes del abdomen superior muestran un adenoma suprarrenal derecho de 2 cm.
Impresión: Atelectasia y derrame laminar crónicos del lóbulo inferior izquierdo, probablemente post quirúrgico. No observo focos de consolidación pulmonar actual. Adenoma suprarrenal derecho.